INFORME DE TC DE TÓRAX

DESCRIPCIÓN DE HALLAZGOS:
Examen técnicamente adecuado, con buena opacificación de la arteria pulmonar y sus ramas. Se observa imagen de trombo en el segmento basal posterior del lóbulo inferior derecho. Tronco de la arteria pulmonar de 33 mm de diámetro. Reflujo de medio de contraste hacia vena cava inferior y venas hepáticas. Cámaras cardiacas de tamaño aumentado, con relación VD/VI > 1. Ateromatosis coronaria con stents en territorio izquierdo. Grandes vasos mediastínicos de trayecto normal. Extensa ateromatosis aórtica y de vasos supraaórticos. No se observan linfonodos mediastínicos aumentados de tamaño. No se observa derrame pleural ni pericárdico. Árbol traqueo-bronquial principal permeable. Pulmones sin imágenes de condensación ni nódulos. Discreto engrosamiento lineal de los septos interlobulillares y cisurales. Bandas atelectásicas del lóbulo superior derecho. Esqueleto torácico sin lesiones traumáticas ni infiltrativas evidentes. Quiste de 30mm en el polo superior renal izquierdo.

IMPRESIÓN DIAGNÓSTICA:
Tromboembolismo pulmonar segmentario basal derecho con signos de sobrecarga ventricular derecha. Signos de congestión pulmonar leve. Cardiomegalia. Ateromatosis aortocoronaria.